Tomografía computada de tórax
Hallazgos: Vía aérea central permeable. Parénquima pulmonar adecuadamente insuflado. Tenues opacidades peribroncovasculares en vidrio esmerilado hacia el lóbulo superior derecho, de aspecto inflamatorio-infeccioso. Corazón y grandes vasos del mediastino de calibre normal, leve calcificación de la pared aórtica. No observo adenopatías hiliares, ni mediastínicas. Cambios degenerativos disco vertebrales dorsales, no observo lesión ósea destructiva torácica.
Impresión: Sin evidencia de diseminación torácica. Opacidades tenues en lóbulo superior derecho, de aspecto inflamatorio - Infeccioso. Calcificación aórtica leve.